TC de tórax

Hallazgos:
Árbol traqueobronquial permeable. Algunas opacidades en vidrio esmerilado bilaterales, de distribución periférica, ubicadas en el LSD y lóbulos inferiores, más marcado a derecha, asociado a algunas bandas parenquimatosas en el segmento basal posterior del lóbulo inferior derecho. No se identifican nódulos sospechosos ni focos de condensación. Superficies pleurales sin alteraciones. No se observa derrame pleural. Corazón de tamaño normal. No se identifica derrame pericárdico. Grandes vasos mediastínicos de calibre y trayecto normales. No se observan linfonodos mediastínicos ni hiliares aumentadas tamaño. Esqueleto torácico sin lesiones de aspecto agresivo.

Impresión:
Neumonía multifocal altamente sugerente de COVID-19.